Tomografía computada de tórax

Hallazgos:
Vía aérea principal permeable. Finas bandas atelectásicas basales bilaterales. No se identifica focos de condensación ni nódulos sospechosos. Nódulo poligonal en la cisura mayor con aspecto de linfonodo intrapulmonar. Leve enfisema paraseptal apical derecho. Superficies pleurales sin alteraciones. Corazón de tamaño normal. Hipertrofia lipomatosa del septo interauricular. Grandes vasos mediastínicos de calibre y trayecto conservados. Ateromatosis aórtica. No se identifican linfonodos hiliares ni mediastínicos mayores de 10 mm. Esqueleto torácico sin lesiones agresivas. Colecistolitiasis y vesicula escleroatrófica.

Impresión:
Leve enfisema pulmonar. Ateromatosis aórtica. Colecistolitiasis.